TC DE TÓRAX

DESCRIPCIÓN DE HALLAZGOS:
Tráquea y bronquios permeables, con algunas secreciones endoluminales traqueales. Engrosamiento bronquial difuso. Atelectasias en banda subsegmentarias bibasales. Retículo y vidrio esmerilado basal posterolateral periférico sin cambios significativos. No han aparecido bronquiectasias ni panalización. Nódulo sólido bilobulado de 11 mm en segmento basal lateral del lóbulo inferior izquierdo (imagen 221) y otro nódulo sólido de 4 mm en segmento apicoposterior del lóbulo superior izquierdo (imagen 112), sin cambios. No han aparecido nuevos nódulos. Trazas de enfisema centrolobulillar y pequeños quistes aéreos pulmonares. No se observa derrame pleural. Leve derrame pericárdico, sin cambios. Corazón de tamaño normal. Grandes vasos mediastínicos de calibre normal. No se observan linfonodos mediastínicos aumentados de tamaño. Secuelas de fracturas de los arcos costales anteriores derechos. No se observan lesiones óseas de aspecto agresivo. Aumento del tamaño de la glándula tiroides, mayor a derecha.

IMPRESIÓN:
Enfermedad pulmonar intersticial conocida con patrón indeterminado para UIP, estable. Nódulos pulmonares izquierdos, estables. Leve derrame pericárdico. Bocio difuso.